TOMOGRAFÍA COMPUTADA DE TÓRAX

HALLAZGOS:
Árbol traqueo-bronquial principal permeable. No se observan imágenes de condensación. Atelectasia parcial del lóbulo medio asociado a dilatación bronquial proximal. Los pequeños nódulos pulmonares visualizados previamente no presentan cambios. Se ha resuelto una opacidad focal del segmento superior del lóbulo inferior derecho. No se han agregado otros nódulos. Superficies pleurales y pericardio sin alteraciones. Corazón de tamaño normal. Grandes vasos mediastínicos de trayecto y calibre normales. Calcificaciones de las paredes aorticas y arterias coronarias. No se observan linfonodos mediastínicos aumentados de tamaño. Esqueleto torácico sin lesiones. Pequeña hernia hiatal. Cambios degenerativos de columna.

IMPRESIÓN DIAGNÓSTICA:
Pequeños nódulos pulmonares sin cambios. Resolución de opacidad focal del lóbulo inferior derecho. Atelectasia parcial del lóbulo medio sin cambios. Ateromatosis aortica. Hernia hiatal.